HALLAZGOS: Árbol traqueo-bronquial principal permeable. Opacidades en vidrio esmerilado en el pulmón derecho, de morfología redondeada predominan en LSD y LM, tanto periféricas como centrales, otras similares más pequeñas aisladas en el segmento anterior del lóbulo superior izquierdo. No se observa focos de condensación. Algunos nódulos calcificados bilaterales de hasta 4 mm, sin cambios. Quistes pulmonares bilaterales de distribución al azar, de pared fina, sin nódulos ni calcificaciones, en general pequeños, alcanzan hasta los 14 mm. Leve engrosamiento septal liso pulmonar bilateral. Derrame pleural bilateral, de moderada cuantía a derecha y leve a izquierda, que determina atelectasia parcial de lóbulos inferiores. Presenta densidad de agua, sin signos de loculación. Bula subpleural del lóbulo inferior izquierdo más pequeña, comprimida por el derrame. Corazón globalmente aumentado de tamaño, con marcada dilatación de las aurículas. No se observa derrame pericárdico. Calcificaciones en arterias coronarias y plano valvular aórtico. Arteria pulmonar dilatada, mide 36 mm, similar a TC previa. Aorta de calibre normal con calcificaciones que predominan en el arco aórtico y comprometen troncos arteriales supraórticos. Persiste la dilatación de arterias segmentarias bilaterales con relación arteria/bronquio > 1. Catéter de inserción periférica derecho con extremo distal en aurícula derecha. No se observan linfonodos mediastínicos aumentados de tamaño. Esqueleto torácico sin lesiones de aspecto agresivo. Edema del tejido adiposo subcutáneo difuso torácico y cervical. Hígado de contorno nodular, con crecimiento del lóbulo caudado y segmentos laterales, y aumento de espacio intersegmentario lateral. Ascitis moderada.
IMPRESIÓN: Focos de vidrio esmerilado pulmonares de predominio derecho, de aspecto inflamatorio - infeccioso, con patrón indeterminado para neumonía COVID-19. Derrame pleural bilateral, mayor a derecha. Algunos signos de edema pulmonar. Enfermedad pulmonar quística bilateral, estable. Cardiomegalia, con acentuada dilatación de las aurículas, considerar cardiopatía restrictiva. La asociación de estos hallazgos con una enfermedad pulmonar quística, plantea, entre las posibilidades diagnósticas, una amiloidosis. Signos de hipertensión pulmonar. Ateromatosis aortocoronaria y supraaórtica. Cirrosis hepática y ascitis.